TC de tórax
Descripción de hallazgos: Adecuada opacificación de la arteria pulmonar y sus ramas. No se observan defectos de llene en el árbol arterial pulmonar. El tronco de la arteria pulmonar mide 27 mm. Corazón de tamaño normal. La relación ventrículo derecho-ventrículo izquierdo es menor de 1. Superficies pleurales y pericardio sin alteraciones. Aorta torácica de trayecto y calibre conservado. Pequeñas calcificaciones aórticas parietales. Persiste prominencia de la vena ácigos, hemiácigos y venas mamarias secundaria a estenosis de la vena cava inferior, sin cambios significativos respecto al estudio previo. Linfonodos hiliares y mediastínicos de tamaño normal. Nódulo tiroídeo izquierdo de 2 cm, sin cambios. Arbol traqueobronquial principal permeable. Nodulo de 4 mm calcificado en el segmento basal medial del LII, sin cambios. Bandas atelectasicas subsegmentarias basales derechas. Persiste hernia diafragmatica posterior derecha, con ascenso de la porción superior del riñon derecho, sin cambios. Hacia el aspecto más anterior y superior de la hernia se observa un nódulo de bordes regulares de 14 mm y 7 UH, que impresiona estar ubicado en el espacio pararrenal anterior que ha aumentado de tamaño con respecto al examen previo. Se observan múltiples quistes renales derechos sin cambios, algunos de ellos con contenido denso. No se observan lesiones óseas traumáticas ni destructivas.
Impresión: Examen negativo para tromboembolismo pulmonar. Dilatación de venas ácigos, hemiácigos y venas mamarias secundarias a estenosis de VCI. Hernia diafragmática posterior derecha sin signos de complicación. Nódulo en espacio pararrenal anterior derecho. Nódulo tiroídeo izquierdo.